Informe de TC de tórax
Hallazgos: Examen técnicamente adecuado, con buena opacificación de la arteria pulmonar y sus ramas. No se observan defectos de llene en el árbol arterial pulmonar compatibles con trombos. Tronco de la arteria pulmonar de 33 mm de diámetro con una relación Ao/Ap = 1. Cardiomegalia, con relación VD/VI < 1. No se observa derrame pericárdico. Grandes vasos mediastínicos sin alteraciones. No se observan linfonodos mediastínicos ni hiliares aumentados de tamaño. Árbol traqueo-bronquial principal permeable. Discreto engrosamiento bronquial difuso. Moderado derrame pleural bilateral, mayor a derecha. Engrosamiento septal liso, asociado a imágenes en vidrio esmerilado en ambos lóbulos superiores y lóbulo medio, más acentuado a derecha. Atelectasia pasiva de los segmentos basal lateral y posterior del lóbulo inferior derecho. Condensación - Atelectasia que compromete la mayor parte de los segmentos basales del lóbulo inferior izquierdo. Esqueleto torácico sin lesiones traumáticas ni destructivas. Foco de enostosis en la 7ª apófisis transversa dorsal izquierda.
Impresión: Examen sin evidencias de tromboembolismo pulmonar. Engrosamiento septal liso asociado a imagen en vidrio esmerilado en ambos lóbulos superiores y lóbulo medio y engrosamiento bronquial difuso, hallazgos que puede estar en contexto de edema pulmonar. Considerar dentro del diagnóstico diferencial hemorragia alveolar. Condensación - Atelectasia del lóbulo inferior izquierdo. Atelectasia pasiva de los segmentos basal posterior y lateral del lóbulo inferior derecho. Cardiomegalia. Dilatación del tronco arterial pulmonar que puede estar en el contexto de hipertensión pulmonar. Moderado derrame pleural bilateral, mayor a derecha.